Tomografía computada de tórax

Descripción de hallazgos:
Árbol tráqueo-bronquial principal permeable, con escasas secreciones traqueales. No se identifica imágenes de condensación. Enfisema de predominio centrolobulillar bilateral moderado, sin cambios. Bandas cicatriciales apicales izquierdas, junto a un nódulo retráctil parcialmente calcificado de 11 mm, sin cambios. (imagen 79) Pequeños nódulos pulmonares sin cambios, el mayor de 6 mm en el segmento apicoposterior del LSI (imagen 109). No han aparecido nuevos nódulos pulmonares. Superficie pleural normal. Corazón de tamaño normal. Pericardio sin alteraciones. Grandes vasos mediastínicos de trayecto y calibre normales. Ateromatosis calcificada aortocoronaria y de vasos supraaórticos. No se observa linfonodos mediastínicos mayores de 10 mm. Reservorio de quimioterapia pectoral derecho, con catéter con extremo distal en aurícula derecha, sin cambios. Focos de enostosis en 6° arco costal posterior derecho y en cuerpo vertebral de T10, sin cambios.

Impresión:
Pequeños nódulos pulmonares bilaterales, estables en tamaño y número. Enfisema pulmonar moderado. Ateromatosis aortocoronaria y de troncos supraaórticos.